HALLAZGOS: Se obtiene contraste adecuado de la arteria pulmonar. No se observa imágenes de trombo. Tronco de la arteria pulmonar de calibre normal. Relación VD/VI mayor a 1. Árbol tráqueo-bronquial principal permeable. Aorta de trayecto y calibre normal. Opacidades reticulares intralobulillares y lineas irregulares en la periferia de ambos lobulos inferiores, compatibles con enfermedad pulmonar intersticial. No se observa panal. No se observa derrame pleural. No se observa linfonodos mediastínicos aumentados de tamaño. Corazón de tamaño normal. Varices esofagicas. Cambios morfologicos del hígado compatibles con daño hepatico cronico.
IMPRESIÓN DIAGNÓSTICA: Examen sin hallazgos sugerentes de TEP. Relacion VD/VI mayor a 1 lo que puede ser signo de sobrecarga VD. Enfermedad pulmonar intersticial, probablemente NSIP (neumonia intersticial no especifica).